INFORME DE TC DE TÓRAX

HALLAZGOS:
Árbol traqueobronquial principal permeable. Leve engrosamiento de la pared traqueal. No se observan focos de condensación. Algunas pequeñas opacidades nodulares en vidrio esmerilado bilaterales de hasta 5 mm (a modo de ejemplo imágenes 53, 69, 120, 125). Discreta engrosamiento septal liso bilateral. Trazas de enfisema centrolobulillar y paraseptal bilateral leve. Bandas atelectásicas subsegmentarias bibasales, con escasas bronquioloectasias de aspecto cicatricial. Nódulo de 6 mm de morfología triangular en la cisura mayor derecha, con aspecto de linfonodo. Grandes vasos mediastínicos de trayecto y calibre habitual. Leve ateromatosis cálcica aórtica. Adenopatía periesofágica inferior derecha de 13 mm. Linfonodos calcificados paratraqueales e hiliares derechos y uno subcarinal de hasta 23 mm. Corazón de tamaño conservado. Leve derrame pericárdico, con espesor de 5 mm. Lesión esclerótica de 5 mm en cuerpo vertebral dorsal medio, con densidad de 1800 UH, que puede responder a un foco enostosis. Signos tomográficos de anemia caracterizados por menor densidad del pool vascular respecto a la pared del miocardio. Cálculos calcificados intravesiculares. Estómago, no distendido, de pared no valorable.

IMPRESIÓN DIAGNÓSTICA:
Pequeños nódulos en vidrio esmerilado bilaterales, de aspecto inflamatorio infeccioso. Engrosamiento septal liso, que pueden traducir signos de congestión pulmonar leve. Trazas de enfisema pulmonar. Mínimo derrame pericárdico. Ateromatosis aórtica. Adenopatía periesofágica derecha, indeterminada. Colecistolitiasis.